INFORME DE TC DE TÓRAX

DESCRIPCIÓN DE HALLAZGOS:
Vía aérea principal permeable. No se observan imágenes de condensación ni nódulos sospechosos. Corazón de tamaño normal. Pericardio sin alteraciones. No se observa derrame pleural. Grandes vasos mediastínicos de calibre y trayecto normales. No se observan defectos de llene en arteria pulmonar y ramas principales. No se identifican adenopatías mediastínicas. Adenopatías epipericárdicas y supradiafragmática derecha de hasta 8 mm. Esqueleto torácico sin lesiones de aspecto infiltrativo. Cambios degenerativos en columna dorsal. Glándula tiroides aumentada de tamaño con extensión intratorácica del lóbulo tiroideo izquierdo y numerosos nódulos hipodensos de hasta 20 mm, con algunas calcificaciones parenquimatosas.

IMPRESIÓN:
Adenopatías pericárdicas y supradiafragmática derecha, de aspecto sospechoso de implante. Bocio multinodular con extensión intratorácico.